Descripción de hallazgos:
Examen técnicamente adecuado, con buena opacificación de la arteria pulmonar y sus ramas. No se observa defectos de llene en el árbol arterial pulmonar, compatibles con trombos. Tronco de la arteria pulmonar de 21 mm de diámetro. Cámaras cardiacas de tamaño conservado con relación VD/VI menor a 1. Restantes vasos mediastínicos sin alteraciones. No se observa linfonodos mediastínicos aumentados de tamaño. Moderado derrame pleural bilateral a derecha y leve a izquierda. Leve derrame pericárdico. Árbol traqueo bronquial principal permeable. Tubo endotraqueal con extremo distal a 90 mm de la carina. Focos de condensación y atelectasia bibasales. Esqueleto torácico sin lesiones traumáticas ni infiltrativas evidentes. Catéter yugular derecho con extremo distal en vena cava superior. Reservorio subcutáneo pectoral izquierdo con catéter con extremo distal en vena innominada.

Impresión:
Examen sin evidencias de tromboembolismo pulmonar. Derrame pleural bilateral. Condensación y atelectasia bibasal.